TOMOGRAFÍA COMPUTADA DE TÓRAX
HALLAZGOS: Árbol tráqueo-bronquial principal permeable. No se observan imágenes de condensación. Leve enfisema centrolobulillar. Atelectasia cicatricial del segmento anterior del lóbulo superior derecho. Opacidad focal periférica alargada en segmento basal lateral del lóbulo inferior derecho de 16 x 6 mm. No se observa derrame pleural. Aorta permeable y de calibre conservado, con placas de ateroma parietales, destacando placa hipodensa irregular a nivel del arco. Tronco de la arteria pulmonar mide 31 mm. No se observa linfonodos mediastínicos aumentados de tamaño. Corazón de tamaño normal. Pequeña hernia diafragmática posterior derecha con contenido adiposo. Aplastamiento de cuerpo vertebral T7. Nódulo tiroideo izquierdo hipodenso de 20 mm.
IMPRESIÓN DIAGNÓSTICA: Atelectasia cicatricial segmentaria del lóbulo superior derecho. Opacidad focal pulmonar derecha de naturaleza indeterminada. Leve enfisema centrolobulillar. Ateromatosis aórtica, con placa de aspecto vulnerable en el arco aórtico. Nódulo tiroideo izquierdo. Aplastamiento vertebral dorsal.